Informe de TC de tórax

Descripción de hallazgos:
Árbol traqueo-bronquial principal permeable. Se identifican múltiples nódulos calcificados en segmento anterior de lóbulo superior izquierdo y uno apical derecho. Bandas atelectásicas múltiples en lóbulo inferior derecho. No se observa focos de condensación ni nódulos sospechosos. Enfisema centrolobulillar leve bilateral de predominio en lóbulos superiores. Bulas en base de pulmón izquierdo, la mayor de 85 mm de diámetro. Derrame pleural laminar basal derecho. Corazón ha aumentado difusamente de tamaño, especialmente en las aurículas. No se observa derrame pericárdico. Calcificaciones parietales en vasos coronarios. Grandes vasos mediastínicos de trayecto conservado. Tronco de arteria pulmonar dilatada, mide 36 mm de diámetro. Calcificaciones parietales en aorta y vasos supraórticos. Dilatación de arterias segmentarias bilaterales No se observa linfonodos mediastínicos aumentados de tamaño. Esqueleto torácico sin lesiones traumáticas ni infiltrativas. Colelitiasis.

Impresión:
Enfisema centrolobulillar leve. Bulas en base pulmonar izquierda. Leve derrame pleural basal derecho. Cardiomegalia. Signos de hipertensión pulmonar. Aterosclerosis aórtica y coronaria.